HALLAZGOS: Árbol tráqueo-bronquial principal permeable. Múltiples focos de condensación y opacidades en vidrio esmerilado mal delimitadas, bilaterales, parcheadas, de predominio periférico. Bandas parenquimatosas subpleurales bibasales. No se observan nódulos sospechosos. Superficies pleurales y pericardio sin alteraciones. No se observa derrame pleural. Corazón de tamaño normal. Grandes vasos mediastínicos de trayecto y calibre normales. No se observan linfonodos mediastínicos aumentados de tamaño. No se identifican lesiones traumáticas ni destructivas en el esqueleto torácico.
IMPRESIÓN: Hallazgos altamente sugerentes de neumonía por COVID-19.